TC DE TÓRAX

HALLAZGOS:
Vía aérea principal permeable. Engrosamiento septal liso y opacidades en vidrio esmerilado pulmonares difusas en los segmentos ventilados. Atelectasia completa del lóbulo inferior derecho y atelectasias en banda basales izquierdas y lóbulo medio. Moderado a extenso derrame pleural izquierdo, con algunos contornos convexos hacia superior que sugieran loculación, presenta densidad de agua. Leve derrame pleural izquierdo. Contenido hiperdenso en el aspecto posterior y basal del espacio pleural izquierdo y también en el receso costofrénico anterior, pudiera ser residual post tratamiento del derrame antiguo. No se observa neumotórax. Grandes vasos mediastínicos de calibre conservado. Calcificaciones aórticas y en troncos supraaórticos. Corazón aumentado de tamaño. Prótesis valvular aórtica. Extensas calcificaciones en arterias coronarias. No se observa derrame pericárdico. Tampoco se observaron adenopatías. Sonda enteral avanzada a abdomen. Catéter central de inserción periférica derecha con extremo distal en vena braquiocefálica derecha. Sin lesiones óseas de carácter infiltrativo. Alambres de esternotomía y electrodos epicárdicos. Leve cantidad líquido libre peritoneal.

IMPRESIÓN:
Signos de congestión pulmonar. Moderado a extenso derrame pleural derecho con algunos signos de loculación. Leve derrame pleural izquierdo. Cardiomegalia. Ateromatosis aortocoronaria.